TC DE TÓRAX

HALLAZGOS:
Tráquea y bronquios fuentes permeables, de calibre normal. Enfisema paraseptal bilateral buloso, de predominio apical. Retículo y panal de abejas asociado a bronquiectasias por tracción de distribución subpleural bilateral, sin claro gradiente craneocaudal; en los lóbulos inferiores el compromiso fibrosante predomina en los segmentos superiores. En la zona media del pulmón el enfisema paraseptal se confunde con las bronquiectasias por tracción y áreas de panalización. Estos hallazgos no han variado significativamente respecto a estudio previo. No se observa imagen de condensación, derrame pleural ni neumotórax. Tampoco nódulos de morfología sospechosa. Adenopatías subcarinal y paratraqueales inferiores de hasta 18 mm en el eje menor. Corazón de tamaño normal. sin derrame pericárdico. Aorta de calibre normal. Ateromatosis calcificada en aorta y vasos coronarios. Tronco de la arteria pulmonar dilatado, mide 34 mm. Esqueleto torácico sin lesiones óseas destructivas. Pequeña hernia hiatal por deslizamiento.

IMPRESIÓN:
Enfisema asociado fibrosis pulmonar, sin variación significativa. Dilatación del tronco de la arteria pulmonar. Adenopatías mediastínicas, también sin cambios. Pequeña hernia hiatal. Ateromatosis aortocoronaria.